TC de tórax
Hallazgos: Tráquea y bronquios principales permeables, con algunas secreciones en el lumen, leve engrosamiento de las paredes bronquiales y fenómenos de impactación mucosa en vía aérea periférica. No se observa imágenes de condensación. Pequeños nódulos pulmonares sólidos menores de 5 mm. Escasas opacidades reticulares pulmonares bilaterales de predominio basal y periférico asociado a algunas bronquiolectasias por tracción. No se observa panalización. Enfisema pulmonar paraseptal y centrolobulillar bilateral leve. Leve derrame pleural bilateral, mayor a derecha. No se observa neumotórax. Grandes vasos mediastínicos de calibre conservado, con extensas placas de ateroma parietales aórticas y en troncos supraaórticos, especialmente a nivel del arco aórtico. Corazón de tamaño normal. Leve derrame pericárdico. Calcificaciones en arterias coronarias y en plano valvular aórtico. Linfonodos mediastínicos de tamaño normal. Catéter venoso yugular derecho con extremo en vena cava superior.
Impresión: Escasos elementos de fibrosis pulmonar cortical, con patrón de posible UIP. Pequeños nódulos pulmonares de aspecto inespecífico. Enfisema pulmonar. Leve derrame pleural bilateral mayor a derecha y leve derrame pericárdico. Ateromatosis cálcica aórtica y de arterias coronarias.